Tomografía computada de tórax
Descripción de hallazgos: Se ha retirado la vía venosa derecha y el tubo de traqueostomía. Tubos de drenaje izquierdos en situación retroesofagica, sin cambios de posición respecto a examen previo. Se ha retirado el material protésico esofágico, evidenciando probable defecto de la pared esofágica en el aspecto posterolateral izquierdo, con disminución de volumen de la colección hidroaérea periesofágica izquierda inferior. Se observa rexpansión del parénquima pulmonar, con disminución de tamaño de las condensaciones - atelectásicas bibasales Disminución del derrame bilateral a derecha persiste con componente encapsudado posterior. Fractura del 9º arco costal posterior izquierdo, con signos de consolidación. Sonda enteral con extremo infradiafragmático. Linfonodos mediastínicos sin cambios. Resto del examen sin cambios significativos
Impresión: Derrame pleural bilateral, de menor cuantía que en examen previo, a derecha persiste parcialmente encapsulado. Colección hidroaerea periesofagica izquierda, de menor cuantía. Retiro el material protésico esofágico, con probable defecto de la pared esofágica en el aspecto posterolateral izquierdo. Mejor expansión de ambos campos pulmonares en comparación con estudio previo. Resto sin cambios significativos.